TC de tórax

Hallazgos:
Árbol tráqueo-bronquial principal permeable. Grandes vasos mediastínicos de trayecto y calibre normal. Nodulo de 1,5 mm en el segmento anterior del lobulo superior derecho. Nodulo calcificado de 3 mm de diámetro en el segmento anterior del lobulo superior izquierdo. No se observa derrame pleural. No se observa linfonodos mediastínicos aumentados de tamaño. Corazón de tamaño normal.

Impresión:
Nodulo pulmonar calcificado de aspecto benigno en el lobulo superior izquierda. Nodulo de naturaleza indeterminada en el lobulo superior derecho.